TC de tórax
Hallazgos: Adquisición en espiración, lo que limita la evaluación del examen. Árbol traqueo-bronquial principal permeable, de paredes levemente engrosadas. Enfisema centrolobulillar y paraseptal, de predominio en lóbulos superiores. Opacidades en vidrio esmerilado de predominio en zonas de declive, posiblemente secundario a posición e hipoventilación. No se observa imágenes de condensación. Nódulos sólidos de hasta 8 mm en los segmentos basal y lateral del LID (imágenes 96, 102, 106, 108). Derrame pleural bilateral, leve a izquierda y moderado a severo a derecha, que determina atelectasia completa del LII y parcial del segmento basal posterior del LID, pasivas. No se observa realce pleural ni signos de tabicación. Pericardio sin alteraciones. Corazón de tamaño normal. Calcificaciones coronarias. By-pass aortocoronarios y mamaria a DA permeables. Aorta ascendente mide 44 mm de diámetro transverso. Dilatación aneurismática de la aorta descendente proximal, de 9 cm de longitud, que se origina a 15 mm de la subclavia izquierda e impresiona secundaria a una úlcera aterosclerótica. El diámetro máximo a este nivel es de 5, 7 cm. Dilatación aneurismática de la aorta descendente, con endoprótesis bien situada, sin imágenes sugerentes de endoleaks, en este estudio no angiográfico. Leves placas calcificadas aorticas. Tronco de la arteria pulmonar de tamaño normal (28 mm). No se observa adenopatías mediastínicas ni hiliares. Acuñamiento anterior del cuerpo vertebral T6. Alambres de esternotomía media continuos. Esófago de paredes engrosadas, de aspecto edematoso. Catéter venoso yugular derecho, con extremo en VCS. Quiste renal izquierdo.
Impresión: Derrame pleural bilateral, moderado a severo a izquierda y leve a derecha, sin signos de complicación. Atelectasia completa del LII y parcial del LID. Enfisema pulmonar. Opacidades en vidrio esmerilado, posiblemente por hipoventilación. Nódulos pulmonares derechos, de origen indeterminado. Endoprótesis de aorta descendente sin signos complicación. Aneurisma de de aorta ascendente y descendente proximal, mayor en este último nivel. Ateromatosis aortica y calcificaciones coronarias. Fractura flexocompresiva de T6. Quiste renal izquierdo.